Tomografía computada de tórax

Descripción de hallazgos:
Persisten dos nódulos de 5 mm en segmento medial del lóbulo medio, sin cambios. En el lóbulo superior derecho, un nódulo adyacente al bronquio subsegmentario anterior, aumentado de tamaño de modo que en el estudio actual mide 11 mm. Nódulo subpleural de 4 mm del segmento posterior del lóbulo inferior derecho, no ha variado significativamente. Dos nódulos de 6 mm cada uno en segmento basal antero medial del lóbulo inferior izquierdo permanecen sin variaciones significativas. Un nódulo de 2 mm en segmento anterior del lóbulo superior izquierdo, permanece sin cambios. Nódulo de 3.5 mm en segmento anterior del lóbulo superior izquierdo, sin variación. Un nódulo de segmento superior del lóbulo inferior izquierdo, en el estudio actual mide 4 mm, ha aumentado de tamaño. En el segmento basal posterior del lóbulo inferior derecho el nódulo ubicado en la bifurcación bronquial mide 14 mm, ha aumentado de tamaño. No se observa nuevos nódulos pulmonares. Árbol traqueo bronquial principal permeable. No observo derrame pleural. No observo adenopatías mediastínicas. No se observan lesiones óseas.

Impresión:
Control de enfermedad neoplásica diseminada, algunos nódulos pulmonares han aumentado de tamaño respecto a control previo.